Tomografía computada de tórax
Descripción de hallazgos: Valvula aórtica bicúspide bicomisural, con rafe fusionado derecho - no coronariano y calcificado. Importante esclerosis valvular con Score de calcio de 6087 UA. Las medidas de la aorta son las siguientes: Anillo valvular 22 x 25 mm. Senos de Valsalva 37 x 40 x 42 mm. Unión sinotubular 38 x 38 mm. Aorta ascendente proximal 44 x 42 mm Aorta ascendente tubular 49 x 54 mm. Aorta ascendente distal 41 x 41 mm. Arco transverso 31 x 32 mm. Istmo 25 x 29 mm Aorta descendente proximal 30 x 30 mm. Aorta supradiafragmática 28 x 29 mm. No se identifica hematomas murales ni flap de disección, tampoco placas de ateroma parietales aórticas. Tronco vasculares supraaórticos de calibre normal, permeables, elongados. Orígenes del tronco celíaco, arteria mesentérica superior y arterias renales permeables y de calibre normal. Arteria coronaria izquierda nace del seno coronario izquierdo, el tronco es un vaso muy corto, que se bifurca en ramas DA y circunfleja. La arteria CD nace de la unión sinotubular derecha. Dominancia derecha. Hipertrofia concéntrica ventricular izquierda, con septo ventricular de 16 mm de espesor y pared lateral de 12 mm. Dilatación ventricular izquierda, con diámetro final diastólico en tres cámaras de 56 mm. Pericardio a 7 mm del reborde esternal posterior. No hay derrame pericárdico. Arteria pulmonar de calibre normal, mide 27 mm. Tráquea y bronquios de calibre normal. No se identifican lesiones nodulares pulmonares ni áreas de condensación. No hay evidencias de derrame pleural. No se identifica adenopatías en mediastino. No se observa lesiones óseas. Dos nódulos exofíticos renales izquierdos espontáneamente hiperdensos, el mayor de 11 mm, que no realzan tras la administración de medio contraste, posiblemente quistes con contenido denso. Otros quistes corticales renales izquierdos y pequeño quiste hepático en el segmento VII. Lesión focal hepática con caracteres de hemangioma en el segmento IVa, de 13 mm.
Impresión: Válvula aórtica bicúspide, con rafe fusionado Sievers 1. Esclerosis valvular aórtica severa. Dilatación de la raíz aórtica y aorta ascendente. Hipertrofia y dilatación ventricular izquierda.